Informe de TC de tórax

Descripción de hallazgos:
Árbol traqueo-bronquial principal permeable. No se observa imágenes de condensación ni nódulos pulmonares sospechosos. Nódulos pericisurales de morfología poligonal, a derecha de 5 mm y otros a izquierda de hasta 3 mm, con el aspecto de linfonodos intrapulmonares y que no han variado. Nódulo calcificado en segmento apical del lóbulo superior derecho (imagen 62), benigno. Atelectasia subsegmentaria lingular. Engrosamiento pleural liso hacia el aspecto posterior de los lóbulos inferiores sin cambios. Corazón de tamaño normal. Pericardio sin alteraciones. Grandes vasos mediastínicos permeables, de calibre conservado. No se observan linfonodos mediastínicos, hiliares ni axilares mayores de 10 mm. Linfonodo retrocrural derecho de 6 mm. Esqueleto torácico sin lesiones infiltrativas evidentes. Pequeña imagen esclerótica en cuerpo vertebral de T5, sin cambios. Puede corresponder a foco de enostosis. Glándula tiroides aumentada de tamaño y de aspecto heterogéneo, sin cambios. Reservorio de quimioterapia en región pectoral izquierda con extremo distal de catéter insinuado en vena cava superior.

Impresión:
Estudio sin evidencias de diseminación en el tórax. Discreto engrosamiento pleural liso bibasal inespecífico, sin cambios. Bocio difuso.